TC DE TÓRAX
HALLAZGOS: Árbol traqueobronquial principal permeable. No se observan focos de condensación ni nódulos sospechosos. Superficie pleurales y pericardio sin alteraciones. Corazón de tamaño normal. Grandes vasos mediastínicos de trayecto y calibre normal. Emergencia común de tronco braquiocefálico y arteria carótida común izquierda desde el arco aórtico como variante anatómica. No se observan linfonodos mediastínicos mayores de 10 mm. Esqueleto torácico sin lesiones de aspecto agresivo. Ateromatosis cálcica de aorta abdominal.
IMPRESIÓN: Examen torácico sin hallazgos patológicos.